Hallazgos. Adecuado contraste de la arteria pulmonar y sus ramas, no se observa defectos de llenado que sugieran trombos. Tronco arterial pulmonar de calibre normal. Corazón de tamaño normal, sin derrame pericárdico. Aorta torácica permeable y de calibre normal. Leve derrame pleural izquierdo y laminar derecho, de menor cuantía que en examen previo. No se observan adenopatías. Catéter central derecho con extremo distal en vena cava superior. Sonda enteral avanzada a abdomen. Atelectasia parcial de los lóbulos inferiores. Vía aérea principal permeable. Secreciones traqueales. Tubo traqueal a 45 mm de la carina. No se observa condensaciones, sólo un foco en vidrio esmerilado en el lóbulo superior izquierdo. Secuelas de fracturas costales derechas. Esclerosis y fractura por aplastamiento de T7, con leve pérdida del alineamiento del muro posterior vertebral.

IMPRESIÓN:
Sin evidencias de tromboembolismo pulmonar. Atelectasias bilaterales. Leve derrame pleural izquierdo. Fractura vertebral dorsal.